Tomografía computada de tórax

Hallazgos:
Árbol traqueo-bronquial principal permeable. Enfisema pulmonar centrolobulillar confluente y paraseptal sustancial. Pequeños nódulos pulmonares cavitados centroacinar de predominio en los lóbulos superiores asociados a algunos quistes pulmonares, similar distribución. Destaca la presencia de nódulos en vidrio esmerilado también centroacinares que comprometen todos los lóbulos pulmonares, principalmente las regiones superiores. No se identifica imágenes de condensación. No se observa derrame pleural y pericárdico. Corazón de tamaño normal. Stent en arteria CD. Grandes vasos mediastínicos de trayecto y calibre normales. Ateromatosis aortocoronaria. No se identifica linfonodos mediastínicos aumentados de tamaño. Esqueleto torácico sin lesiones traumáticas ni destructivas. Pequeña hernia hiatal por deslizamiento.

Impresión diagnóstica:
Pequeños nódulos y quistes pulmonares sugerentes de Histiocitosis de células de Langerhans. Sin embargo, los nódulos en vidrio esmerilado descritos no son característicos de hasta entidad y su naturaleza es indeterminada, por lo que se sugiere controlar. Enfisema pulmonar Ateromatosis aortocoronaria.